Hallazgos:
Tráquea y bronquios principales permeables y de calibre conservado. En el lóbulo inferior izquierdo y en la língula se observan opacidades en vidrio esmerilado de distribución parchada algunas de ellas de predominio periférico y otras peribroncovascular que en el contexto clínico sugieren una enfermedad infecciosa pulmonar. Dos focos corresponden a condensación y se ubican en la língula. Opacidades lineales de aspecto atelectásico basal izquierdo. No se observa derrame pleural. Grandes vasos de configuración y calibre conservado. Corazón de tamaño normal. Leve cantidad de líquido pericárdico. Litiasis renal bilateral. En el riñón derecho llama la atención la aparición de focos espontáneamente hiperdensos en la corteza, que impresionan corresponder a retención de contraste en focos inflamatorios renales.

Impresión diagnóstica:
Las opacidades pulmonares descritas en lóbulo inferior izquierdo y língula, son compatibles con un compromiso infeccioso, dado el contexto del paciente. Focos de retención de contraste en el riñón derecho que plantean el diagnóstico de una pielonefritis aguda asociada. Litiasis renal bilateral.